HALLAZGOS:
Examen técnicamente adecuado, con buena opacificación de la arteria pulmonar y sus ramas. No se observan defectos de llene en el árbol arterial pulmonar compatibles con trombos. Tronco de la arteria pulmonar de 21 mm de diámetro. Cámaras cardiacas de tamaño conservado, con relación VD/VI < 1. Aorta elongada y tortuosa. Vasos supra aórticos tortuosos, como variante anatómica la arteria vertebral izquierda nace del arco aórtico. Ateromatosis cálcica aórtica y coronaria. No se observan linfonodos mediastínicos aumentados de tamaño. Superficies pleurales y pericardio sin alteraciones. Árbol traqueo-bronquial principal permeable. Pulmones adecuadamente insuflados, sin imágenes de condensación. No se observan nódulos mayores a 4mm. Esqueleto torácico sin lesiones traumáticas ni infiltrativas evidentes. Espondilosis dorsal. Nódulo tiroideo derecho hipodenso de 13mm. Nefrolitiasis izquierda de 18mm y 442UH, con una burbuja aérea adyacente. Lesión quística, sin calcificaciones ni tabiques de 42mm en el polo superior del riñón izquierdo.

IMPRESIÓN:
Examen sin evidencias de tromboembolismo pulmonar. Ateromatosis cálcica aórtica y coronaria. Nódulo tiroideo derecho. Espondilosis dorsal. Quiste renal izquierdo de aspecto simple. Nefrolitiasis izquierda no obstructiva, con una burbuja aérea adyacente.